TOMOGRAFÍA COMPUTADA DE TÓRAX

DESCRIPCIÓN DE HALLAZGOS:
Árbol traqueo-bronquial principal permeable. Pulmón derecho disminuido de tamaño. Cambios postquirúrgicos por segmentectomías derechas, sin cambios respecto a estudio previo. No se observa aparición de nuevos nódulos, los nódulos pulmonares bilaterales presentes en exámenes previos no han variado en su tamaño. Superficies pleurales y pericardio sin alteraciones. Corazón de tamaño normal. Ateromatosis calcificada aortica. Grandes vasos del mediastino de calibre conservado. No se observa adenopatías mediastínicas aumentadas de tamaño. Esqueleto torácico sin lesiones infiltrativas evidentes. Secuelas de fracturas costales derechas.

IMPRESIÓN DIAGNÓSTICA:
Nódulos pulmonares bilaterales, sin cambios significativos respecto a estudio previo.